TOMOGRAFÍA COMPUTADA DE TÓRAX

HALLAZGOS:
Árbol tráqueo-bronquial principal permeable. Leve engrosamiento bronquial bilateral. Grandes vasos mediastínicos de trayecto y calibre normal. Enfisema paraseptal y centrolobulillar bilateral, de predominio lóbulos superiores, mayor a derecha, con bulas bilaterales de hasta 3 cm. Leve aumento de atenuación en vidrio esmerilado bilateral, mayor en lóbulos superiores y leve retículo subpleural. Sin imágenes de condensación ni nódulos sospechosos. No se observa derrame pleural. No se observa linfonodos mediastínicos aumentados de tamaño. Corazón de tamaño normal.

IMPRESIÓN DIAGNÓSTICA:
Enfisema moderado paraseptal y centrolobulillar bilateral. Signos sugerentes de enfermedad bronquiolar e intersticial relacionada al tabaco.